Informe de TC de tórax

Hallazgos:
Árbol tráqueo-bronquial principal permeable. Pulmones bien insuflados, sin imágenes de condensación. Atelectasia subsegmentaria de la base pulmonar izquierda. En el segmento lingular superior se observa un tenue nódulo semisólido de 4 mm (imagen 83). No se observa derrame pleural. No se observa linfonodos mediastínicos aumentados de tamaño. Ganglios calcificados paratraqueales. Corazón de tamaño normal. Grandes vasos mediastínicos de trayecto y calibre normal. Placas de ateroma aórticas, con algunas calcificaciones. Marcapasos bicameral con electrodos en aurícula y ápex ventricular derechos.

Impresión:
Nódulo semisólido del lóbulo superior izquierdo de naturaleza indeterminada. Ateromatosis aórtica.